Tomografía computada de tórax
Descripción de hallazgos: Derrame pleural derecho. Tráquea y bronquios principales permeables. En el hemitórax derecho se observa un extenso derrame pleural, que no sigue la situación declive, compatible con loculación de éste. Luego del uso de contraste endovenoso no se observa captación destacada de la pleura parietal ni engrosamientos nodulares. El parénquima pulmonar adyacente se encuentra disminuido de volumen en forma pasiva. Leve derrame pleural izquierdo asociado a discreta condensación subpleural. En el lóbulo superior izquierdo se observan algunas opacidades en “vidrio esmerilado”, inespecíficas, que pudieran corresponder a cambios inflamatorios del parénquima pulmonar. En el mediastino los grandes vasos presentan configuración y calibre normal. Corazón de tamaño conservado. No se observan linfonodos mediastínicos aumentados de tamaño. Vía venosa con extremo en vena cava. Linfonodos cervicales levemente prominentes.
Impresión diagnóstica: Derrame pleural derecho loculado. Leve derrame pleural izquierdo. Ateletasia pulmonar pasiva en ambos lados, relacionada al derrame. Los focos de “vidrio esmerilado” visibles en el lóbulo superior izquierdo pudieran corresponder a un compromiso inflamatorio del parénquima pulmonar.